TC de tórax
Descripción de hallazgos: Árbol traqueo bronquial principal permeable. Parénquima pulmonar de estructura conservada, sin focos de condensación. Nódulo sólido de 3mm en segmento basal lateral de LID. Superficies pleurales sin alteraciones. Vasos mediastínicos de calibre normal. Corazón de tamaño normal. Pericardio sin alteraciones. Adenopatía subcarinal de 16 mm. Linfonodos paraesofágicos de 7 y 9 mm respectivamente. Esqueleto torácico sin alteraciones.
Impresión: Nódulos sólidos bilaterales de naturaleza indeterminada. Adenopatías subcarinal y paraesofagicas.